Informe de TC de tórax

Hallazgos:
Árbol traqueobronquial permeable, de trayecto y calibre normal, sin imágenes que sugieran compresiones extrínsecas ni estrechamiento de la luz traqueal o bronquial principal. Grandes vasos mediastínicos de trayecto y calibre normal, permeables. Corazón de tamaño normal. No aprecio masas ni adenopatías mediastínicas. Timo de densidad tomográfica normal, homogénea. Ambos pulmones se encuentran bien expandidos, sin lesiones malformativas ni alteraciones en la densidad y estructura del parénquima. No aprecio ocupación del espacio pleural.

Impresión:
Examen sin hallazgos de significado patológico.